Tomografía computada de tórax

Hallazgos:
Múltiples lesiones blásticas costales de aspecto agresivo, con compromiso de partes blandas en relación a los arcos costales de la quinta y sexta costilla a derecha, sexta y novena costilla izquierdas. Pulmones con un patrón nodular de distribución perilinfática, en forma bilateral de predominio en las bases, asociado a engrosamiento de los septos interlobulillares. Árbol tráqueo-bronquial principal permeable. Grandes vasos mediastínicos de trayecto y calibre normal. Calcificaciones parietales del cayado y aorta descendente. No se observa derrame pleural. No se observa linfonodos mediastinicos mayores de 10 mm de diámetro. Corazón de tamaño normal. Múltiples lesiones blásticas vertebrales. Barras de fijación con tornillos transpediculares de D3 a D9.

Impresión diagnóstica:
Lesiones de aspecto agresivo costales y vertebrales, compatibles con implantes secundarios. Hallazgos descritos en pulmones compatibles con linfangitis carcinomatosa.